Informe de TC de tórax

Hallazgos:
Traquea y bronquios permeables, de calibre conservado. Leve enfisema pulmonar centro-lobulillar en los lóbulos superiores. No se observan focos de condensación ni nódulos mayores de 3 mm. Superficies pleurales normales. Grandes vasos de trayecto y calibre conservado. Corazón de tamaño normal. Pericardio sin alteraciones. Linfonodos hiliares y mediastínicos de tamaño normal. Glándula tiroides de estructura heterogénea con imágenes nodulares en su espesor.

Impresión diagnóstica:
Enfisema pulmonar.